Informe de TC de tórax
Hallazgos: Masa central en el lóbulo inferior derecho, que oblitera el bronquio intermedio, determinando atelectasia completa de lóbulo medio y lóbulo inferior derecho, con contenido hipodenso bronquial distal. Se extiende al mediastino subcarinal, oblitera el plano adiposo con el aspecto posterior auricular izquierdo y con el esófago, tampoco se reconoce plano de clivaje con la vena pulmonar inferior derecha en este estudio no contrastado. Hiperinsuflación compensatoria en lóbulo superior derecho. Líquido laminar pleural derecho. No se observa derrame pleural izquierdo. No se identifica áreas de condensación ni lesiones nodulares pulmonares. Corazón de tamaño normal. Calcificación en arterias coronarias. Arteria pulmonar de calibre normal. Aorta calibre y trayecto normales, con placas de ateroma calcificadas en las paredes. Adenopatía de 8 mm retrotraqueal. Glándula tiroides con nódulos hipodensos bilaterales. No se identifica lesiones óseas destructivas. Cambios degenerativos de la columna dorsal. Lesión hipodensa exofítica cortical renal derecha de aspecto quístico y calcificaciones no obstructivas en el seno renal derecho.
Impresión: Masa central del lóbulo inferior derecho con compromiso endobronquial, según lo descrito, pudiera ser de origen neoplásico. Pequeña adenopatía retrotraqueal. Ateromatosis aortocoronaria. Nódulos tiroideos.